HALLAZGOS:
A nivel del hemitórax superior derecho, improntando el segmento posterior del lóbulo superior persiste una masa ovalada, bien delimitada, con ángulos obtusos respecto al parénquima pulmonar, que mide 7.4 cm., no presenta cambios significativos respecto a examen previo, salvo algunas burbujas en su espesor, y un aparente foco de pequeña comunicación con el árbol tráqueo bronquial del lóbulo superior derecho. A nivel del lóbulo inferior derecho se advierte foco de consolidación con broncograma aéreo y moderada disminución de volumen de los segmentos basales, que en estudio de junio del presente año correspondían a áreas en vidrio esmerilado. Leve enfisema intersticial en torno a los vasos de hilio pulmonar derecho, y subpleural en la periferia de los segmentos basales. En el lóbulo inferior izquierdo se observa una banda parenquimatosa de forma irregular, más probablemente atelectasia. Derrame pleural derecho de leve cuantía, no evidente en estudio previo. La aorta y la arteria pulmonar son de calibre normal, calcificaciones aórticas. Ganglios mediastínicos paratraqueales inferiores, inferiores a 10 mm. Corazón de tamaño normal. Derrame pericárdico laminar. Las imágenes del abdomen superior muestran engrosamiento nodular de ambas glándulas suprarrenales, lo que no era evidente en estudio de abril del presente año. Litiasis renal derecha no obstructiva. Persiste aplastamiento del cuerpo vertebral D12. Múltiples fracturas costales de arcos anteriores bilaterales, con signos de consolidación.

IMPRESIÓN DIAGNÓSTICA:
Lesión pleural superior derecha con características sugerentes de hematoma, que no se modificado significativamente respecto a exámenes previos salvo pequeñas burbujas de gas intralesionales y una fina comunicación al árbol bronquial. Los focos en vidrio esmerilado visibles en estudio en estudio previo, ha evolucionado hacia áreas de consolidación en el lóbulo inferior derecho, y atelectasia en el lóbulo inferior izquierdo. Mínimo derrame pleural derecho. Engrosamiento nodular de las glándulas suprarrenales. Fracturas costales, fractura flexo-compresiva de vértebra dorsal baja y alteración difusa del esqueleto en el contexto de su enfermedad de base.